Hallazgos: Vía aérea principal permeable. Cambios fibrocicatriciales del lóbulo superior derecho, con material de sutura. Pequeños y escasos nódulos pulmonares bilaterales, de hasta 2 mm, sin cambios significativos. No hay focos de condensación. Superficies pleurales lisas. No se observa derrame pleural. Corazón de tamaño normal. Calcificaciones de la válvula aórtica. Grandes vasos del mediastino de calibre normal. Ateromatosis cálcica aórtica y de troncos supra aórticos. No se observa adenopatías mediastínicas. Hernia de Bochdalek izquierda con contenido adiposo. No se observa lesión ósea traumática ni destructiva en el esqueleto torácico.
Impresión: Pequeños nódulos pulmonares de naturaleza indeterminada, sin cambios significativos. Ateromatosis cálcica aórtica y de troncos supra aórticos.